TC de tórax
Descripción de hallazgos: Árbol tráqueo-bronquial principal permeable. Foco de condensación con algunas calcificaciones del lóbulo inferior izquierdo, sin variación. Tenue opacidad en vidrio esmerilado y bandas atelectásicas en los segmentos basales del lóbulo inferior izquierdo. Derrame pleural derecho moderado, con engrosamiento pleural nodular y multiples tabiques a derecha. Nódulo calcificado en segmento apical del lóbulo superior derecho, benigno. Nódulo de 3 mm en segmento medial del lóbulo medio. Opacidades nodulares bilaterales en vidrio esmerilado, la mayor de 8 mm en segmento apicoposterior del lóbulo superior izquierdo. Grandes vasos mediastínicos de calibre conservado, con placas de ateroma calcificadas en aorta y troncos supraaórticos. Elongación del tronco arterial braquiocefálico. Oclusion subclavia izquierda. No se observa linfonodos mediastínicos aumentados de tamaño. Corazón aumentado de tamaño, con crecimiento de aurícula derecha. Catéter venoso yugular derecho con extremo insinuado en aurícula derecha. Fracturas por aplastamiento con acuñamiento anterior de los cuerpos vertebrales T5 y en menor medida T7, que en retrospectiva ya existían en TC de octubre 2011, no se asocian a aumento de volumen de partes blandas. Osteopenia difusa. Suturas metálicas de esternotomía, con fragmento metálico de la más craneal y restantes continuas.
Impresión: Foco de condensación persistente del lóbulo inferior derecho. Colección pleural derecha sugerente de empiema. Ateromatosis cálcica de aorta y troncos supraaórticos. Oclusión subclavia izquierda. Fracturas por aplastamiento de T5 y T7, osteopenia.